Informe de TC de tórax

Hallazgos:
Árbol tráqueo-bronquial principal permeable. Tubo traqueal con extremo distal a 70 mm de la carina, en situación alta. Secreciones en la tráquea distal. Ha aparecido una opacidad nodular periférica en el segmento superior de la língula. Ha aparecido leve derrame pleural derecho, asociado a una atelectasia pasiva de los segmentos basales posterior y lateral del lóbulo inferior ipsilateral y atelectasias subsegmentarias en los segmentos superior del lóbulo inferior derecho y basal posterior del lóbulo inferior izquierdo. Corazón de tamaño normal. Grandes vasos mediastínicos de trayecto y calibre normales. Catéter venoso central derecho con extremo distal en vena braquiocefálica derecha. No se observa linfonodos mediastínicos aumentados de tamaño. No se identifican lesiones óseas de aspecto agresivo en el esqueleto torácico. Sonda de alimentación cursando a través del esófago, con extremo distal en el cuerpo gástrico.

Impresión:
Opacidad pulmonar focal en la língula, no presente en estudio previo, de probable origen inflamatorio. Derrame pleural derecho leve, no presente en estudio previo. Atelectasias bibasales. Tubo traqueal en posición alta.